Descripción de hallazgos:
Lobectomía superior izquierda. Masa mediastínica perihiliar izquierda sin variaciones significativas respecto a examen previo. El componente supraaortico de esta masa ha aumentado significativamente de tamaño. Mide 4,3 cm de diámetro en el eje mayor y medía 2,6 cm en control previo. Adenopatía paraaórtica izquierda de 15 mm (medía 19 mm). En el parenquima pulmonar izquierdo adyacente al hilio han aparecido opacidades focales que siguen los ejes broncovasculares. Signos de invasión de arteria pulmonar izquierda. Pequeños nódulos pulmonares y subpleurales derechos sin variaciones con respecto a control previo. Leve derrame pleural izquierdo. Corazón de tamaño normal. Ateromatosis cálcica de la aorta. Fractura de la septima costilla izquierda, con callo oseo en formación.

Impresión diagnóstica:
Control de Ca pulmonar, con aumento del compromiso mediastínico y aparición de opacidades focales en el parenquima pulmonar perihiliar izquierdo. Pequeños nódulos pulmonares derechos sin cambios.